Hallazgos:
Examen técnicamente adecuado, con buena opacificación de la arteria pulmonar y sus ramas. No se observan defectos de llene en el árbol arterial pulmonar compatibles con trombos. Tronco de la arteria pulmonar de 27 mm de diámetro. Grandes vasos mediastínicos sin alteraciones. Ateromatosis aórtica. No se observan linfonodos mediastínicos aumentados de tamaño. Pleura y pericardio sin alteraciones. Árbol traqueo-bronquial principal permeable. Moderado enfisema centrolobulillar y paraseptal, de predominio en lóbulos superiores. Pequeños focos de relleno alveolar a nivel de la língula. Atelectasias en banda en el segmento superior del lóbulo inferior derecho y en ambos segmentos basales de los lóbulos inferiores. Esqueleto torácico sin lesiones traumáticas ni infiltrativas evidentes.

Impresión:
Examen sin evidencias de tromboembolismo pulmonar. Focos de relleno alveolar en la língula. Moderado enfisema pulmonar. Atelectasias en banda en ambos lóbulos inferiores. Ateromatosis aórtica.